Informe de TC de tórax

Hallazgos:
Examen técnicamente adecuado, con buena opacificación de la arteria pulmonar y sus ramas. Defecto de llene de una rama subsegmentaria del segmento basal lateral del lóbulo inferior izquierdo, compatible con trombo. Tronco de la arteria pulmonar de 22 mm de diámetro. Cámaras cardiacas de tamaño conservado, con relación VD/VI < 1. Leve ateromatosis del arco aórtico y aorta descendente. Como variante anatómica destaca una arteria vertebral izquierda que nace del arco aórtico No se observan linfonodos mediastínicos aumentados de tamaño. No se observa derrame pleural ni pericárdico. Árbol traqueo-bronquial principal permeable. No se observan imágenes de condensación. Nódulo paracisural izquierdo de 4 mm en segmento superior del lóbulo inferior izquierdo (imagen 139) Cambio degenerativo de la columna dorsal. No se observan lesiones óseas traumáticas ni infiltrativas.

Impresión diagnóstica:
Signos de tromboembolismo pulmonar subsegmentario basal lateral izquierdo. Ateromatosis aórtica. Nódulo pulmonar paracisural izquierdo, inespecífico.